Tomografía computada de tórax
Hallazgos: Artefacto por movimiento respiratorio en las bases. Tráquea y bronquios principales permeables, con algunas secreciones. Leve dilatación bronquial en los lóbulos inferiores. Leve enfisema centrolobulillar bilateral. No se observa condensaciones ni nódulos pulmonares sospechosos. Escaso retículo subpleural y bronquiolectasias en lóbulos inferiores. No se observa derrame pleural. Corazón de tamaño normal. Calcificaciones coronarias y del plano valvular aórtico. Grandes vasos mediastínicos de trayecto y calibre normal. Ateromatosis aortica y de vasos supraaórticos. No se observa linfonodos mediastínicos aumentados de calibre. Discopatías multisegmentarias. Lesión insuflativa del arco costal posterior 11º derecho, de aspecto no agresivo. Nódulo tiroideo hipodenso izquierdo.
Impresión: Enfisema pulmonar leve. Incipientes cambios fibróticos pulmonares bibasales. Ateromatosis aórtica, coronaria y de vasos supraaórticos. Nódulo tiroideo izquierdo.